TOMOGRAFÍA COMPUTADA DE TÓRAX

DESCRIPCIÓN DE HALLAZGOS:
Vía aérea principal permeable. Opacidad focal mal delimitada en vidrio esmerilado que mide aproximadamente 20 mm de diámetro, de segmento posterior del lóbulo superior derecho. Nodulo de 5 mm en este mismo segmento. Por lo menos tres nodulos de 4 a 5 mm en LID. Bandas retráctiles con calcificaciones gruesas en el segmento ápico- posterior del lóbulo superior izquierdo. Tenues densidades reticulares subpleurales en los lóbulos inferiores, probablemente por hipoinsuflación. No se observan focos de condensación. Grandes vasos mediastínicos de calibre y trayecto conservado, con elongación de las estructuras arteriales supraaórticas. Calcificaciones en la pared aórtica y en la arteria subclavia derecha. Corazón de tamaño conservado. Linfonodo hiliar derecho de 8 mm en su eje menor. No se identifican linfonodos mediastínicos aumentados de tamaño. No se observa derrame pleural. Foco esclerótico de la apófisis espinosa de la segunda vértebra dorsal de aspecto no agresivo.

IMPRESIÓN:
Opacidad focal en vidrio esmerilado del lóbulo superior derecho de aspecto inespecífico. Podría tener origen inflamatorio. Se sugiere controlar en plazo de 3 meses. Bandas retráctiles en segmento ápico - posterior del lóbulo superior izquierdo de origen posiblemente cicatricial. Ateroesclerosis en la aorta y troncos arteriales supraaórticos. Nódulos pulmonares indeterminados.